Tomografía computada de tórax

Descripción de hallazgos:
Árbol traqueo bronquial principal permeable. Vasos mediastínicos de trayecto y calibre normal. Vía venosa yugular derecha con extremo en aurícula derecha. Sonda enteral en lumen esofágico. Ha disminuido el foco de condensación basal izquierdo y el derrame pleural ipsi lateral. No han aparecido otros focos de condensación. No se observa neumotórax. No se observan linfonodos aumentados de tamaño.

Impresión diagnóstica:
Condensación basal izquierda y derrame pleural ipsi lateral, de menor cuantía que examen previo.